Hallazgos:
Vena subclavia derecha de buen calibre, permeable. Tanto la vena yugular interna como el tronco venoso braquiocefálico derechos son de pequeño calibre, y presentan flujo discontinuo, lo que es compatible con trombosis antigua incompletamente recanalizada. Vena yugular interna y subclavia izquierdas de buen calibre, permeables. Tronco venoso braquiocefálico izquierdo filiforme, y con flujo discontinuo, consistente con trombosis antigua no recanalizada. Reservorio subcutáneo en pared torácica superior izquierda, con extremo del catéter insinuado a la vena cava superior. Vena cava superior permeable, de calibre levemente disminuido con flujo continuo. Vena ácigos permeable, prominente. Extensas colaterales venosas torácicas: en el tejido subcutáneo, especialmente la región supra e infraclavicular derecha, región dorsal derecha, paravertebrales, venas mamarias internas, y colaterales mediastínicas, drenando hacia la vena ácigos, y hacia la vena cava inferior. Varices esofágicas en el tercio superior Vena cava inferior permeable. Aurícula derecha de calibre normal, permeable. VD sin alteraciones. Aorta torácica y arteria pulmonar sin alteraciones.

Impresión diagnóstica:
Trombosis antiguas incompletamente recanalizadas de vena yugular interna derecha y ambos troncos venosos braquiocefálicos, extensa red de colaterales venosas según lo descrito.